TC de tórax

Descripción de hallazgos:
Árbol tráqueo-bronquial principal permeable. Pulmones adecuadamente insuflados, con enfisema centro-lobulillar y paraseptal de predominio en lóbulos superiores. Bandas parenquimatosas densas en ambos ápices pulmonares, asociadas a fenómenos de retracción del parénquima adyacente, de aspecto cicatricial,. Nódulos pulmonares sólidos, bilaterales que en el derecho se encuentran en el lóbulo superior y miden cada uno 3 mm (imagen 72), 4 mm (imagen 80), 5 mm (imagen 84), y 4 mm (imagen 123). En el pulmón izquierdo, en el lóbulo superior en el segmento ápico-posterior hay un nódulo de 4 mm (imagen 73). Pequeños engrosamientos pleuroparenquimatosos en la cara anterior del lóbulo medio derecho y la língula, que producen bronquioloectasias por tracción, de aspecto cicatricial. Impactación mucosa de la vía aérea en el lóbulo medio y língula, asociado leve dilatación bronquial. Corazón de tamaño normal.Pericardio sin alteraciones. Grandes vasos mediastínicos de trayecto y calibre conservados. Escasas placas ateromatosas calcificadas aórticas. No se observan linfonodos mediastínicos aumentados de tamaño. Esqueleto torácico sin lesiones traumáticas ni infiltrativas evidentes. Esófago-yeyuno anastomosis en la región cardial, sin signos de complicación. Cateter de quimioterapia con reservorio en región pectoral superior izquierda y extremo distal en vena cava superior.

Impresión:
Leves cambios cicatriciales apicales. Pequeños nódulos pulmonares bilaterales inespecíficos. Enfisema pulmonar. Ateromatosis aórtica